Tomografía computada de tórax
Descripción de hallazgos: Tubo endotraqueal a 3,5 cm de la carina. Vía aérea central permeable y de calibre normal, con algunas secreciones en la carina. Bronquiectasia cilíndrica aislada en el segmento apical del lóbulo superior derecho. Pulmones sin nódulos sospechosos. Atelectasia de los segmentos basales posteriores de los lóbulos inferiores. A izquierda, en el espesor de la atelectasia, se observa un área redondeada mal delimitada de menor densidad. Leve derrame pleural bilateral, mayor a derecha. Corazón de tamaño normal. Calcificaciones coronarias. Grandes vasos mediastínicos de trayecto y calibre normales. Ateromatosis de la aorta y del origen de supraaórticos. Catéter venoso central subclavio derecho con extremo distal en aurícula derecha y catéter yugular derecho con extremo distal en vena cava superior. No se observan linfonodos mediastínicos mayores de 10 mm. Linfonodo hiliar derecho levemente aumentado de tamaño, de 12 mm. Esqueleto torácico sin lesiones destructivas evidentes. Alteración difusa de la densidad ósea, posiblemente en contexto de enfermedad renal crónica. Sonda de alimentación enteral con extremo distal en fondo gástrico.
Impresión: Atelectasias bibasales, a izquierda con pequeña área hipodensa que puede corresponder a foco de condensación en formación. Leve derrame pleural bilateral. Ateromatosis aortocoronaria.